TC DE TÓRAX
HALLAZGOS: Tráquea y bronquios permeables, de calibre normal. Sin lesiones en el lumen traqueal y bronquio derecho. Aumento del diámetro anteroposterior de la tráquea, hallazgo que se observa en casos de enfermedad bronquial obstructiva crónica. Enfisema centro lobulillar bilateral mayor en los lóbulos superiores. Bula apical derecha de 19 mm. Granulomas calcificados. Se observan nódulos no calcificados en los siguientes segmentos: Apical del lóbulo superior derecho: 5 mm. Segmento medial del lóbulo medio: 7 mm. Apico-posterior del lóbulo superior izquierdo: tres nódulos de 4, 5 y 8 mm. Opacidades lineales de aspecto residual en ambas bases pulmonares, mayor a derecha. Grandes vasos de configuración y calibre conservado. Placas de ateroma calcificada en la pared aórtica y arterias coronarias. Corazón de tamaño normal. Linfonodos mediastínicos normales. Calcificaciones pleurales izquierdas, la mayor de ellas de 15 mm, la que se corresponde con el nódulo visible en la radiografía.
IMPRESIÓN: Hallazgos sugerentes de limitación crónica del flujo aéreo. Enfisema pulmonar. Granulomas calcificados. Nódulos pulmonares de naturaleza indeterminada. Ateroesclerosis aórtica y de arterias coronarias. Calcificaciones pleurales izquierdas, sin significado patológico actual.